TC de tórax

Hallazgos:
Árbol traqueo-bronquial principal permeable. Pulmones sin imágenes de condensación. Pequeños nódulos calcificados de 2 mm en segmento posterior del LSD y apicoposterior del LSI, benignos. Pequeño nódulo de 3 mm en el lóbulo superior izquierdo (imagen 71). Tenue vidrio esmerilado peribronquiolar en el segmento basal medial del lóbulo inferior derecho. Superficies pleurales y pericardio sin alteraciones. Corazón de tamaño conservado. Grandes vasos mediastínicos de trayecto y calibre normales. No se observan linfonodos mediastínicos aumentados de tamaño. Esqueleto torácico sin lesiones traumáticas ni infiltrativas evidentes. Hernias diafragmáticas posteriores bilaterales con contenido adiposo. Imagen hepática hipodensa de 16 mm en el segmento IVb, de aspecto quístico.

Impresión:
Pequeño foco de vidrio esmerilado en el lóbulo inferior derecho, inespecífico, posiblemente de origen inflamatorio.